TC de tórax

Hallazgos:
Árbol traqueo-bronquial principal permeable. Pulmones sin imágenes de condensación. Nódulos pulmonares calcificados de 6 mm en el segmento inferior de la língula (imagen 266) y de 2 mm en el segmento lateral del lóbulo medio (imagen 150), ambos sin cambios. No han aparecido nuevos nódulos. Superficies pleurales y pericardio sin alteraciones. Corazón de tamaño normal. Grandes vasos mediastínicos de trayecto y calibre normales. No se observa linfonodos mediastínicos aumentados de tamaño. Esqueleto torácico sin lesiones. Pequeñas hernias diafragmáticas posteriores con contenido adiposo.

Impresión:
Nódulos pulmonares bilaterales, inespecíficos, estables en tamaño.